TOMOGRAFÍA COMPUTADA DE TÓRAX
DESCRIPCIÓN DE HALLAZGOS: Árbol traqueo-bronquial principal permeable. Cisura accesoria pulmonar inferior derecha, como variante anatómica. Pulmones adecuadamente insuflados, sin imágenes de condensación ni nódulos sospechosos. Pequeño nódulo sólido poligonal subpleural de 3 mm en el segmento apical del LSD (imagen 127), con aspecto de linfonodo intrapulmonar. Pequeños nódulos calcificados bilaterales aislados menores de 3 mm, benignos. Superficies pleurales y pericardio sin alteraciones. Corazón de tamaño normal. Grandes vasos mediastínicos de trayecto y calibre normales. No se observan linfonodos mediastínicos aumentados de tamaño. Esqueleto torácico sin lesiones.
IMPRESIÓN: Sin hallazgos de significado patológico.